TC de tórax

Antecedentes:
Lesión lítica T5. No se cuenta con tomografías previas.

Hallazgos:
Vía aérea principal permeable. No se observa focos de condensación. Varios nódulos pulmonares en vidrio esmerilado, de predominio en los lóbulos superiores, el de mayor tamaño en el segmento anterior del lóbulo superior izquierdo de 10 mm. No se observa derrame pleural ni engrosamiento pleural. Grandes vasos mediastínicos permeables y de calibre normal. Corazón de tamaño normal. No se observa derrame pericárdico. No se observa adenopatías mediastínicas. Lesiones insuflativas que comprometen los elementos posteriores de la vértebra T5 y el cuerpo vertebral de T6, además de otras pequeñas imágenes similares en los arcos costales posteriores de estos mismos niveles. En T5 impresiona existir un pequeño componente de partes blandas que se extiende al canal raquídeo. Focos de enostosis en arcos costales posteriores. Lesión nodular exofítica con densidad partes blandas de 15 mm en el plano cutáneo de la pared torácica paraesternal izquierda inferior, con pequeños vasos a través del tejido adiposo subcutáneo que se dirigen hacia la lesión.

Impresión:
Nódulos pulmonares en vidrio esmerilado bilaterales, de naturaleza indeterminada. Se sugiere controlar en 3 - 6 meses. Lesiones óseas insuflantes en vertebrales dorsales, según lo descrito, con algunos elementos de agresividad. Nódulo cutáneo exofítico en pared torácica anterior izquierda, de naturaleza indeterminada.